Hallazgos: Árbol traqueobronquial permeable. Pequeño traqueocele posterolateral derecho en traquea proximal. Pulmones adecuadamente insuflados, sin imágenes de condensaciones. Nódulo sólido de 5 mm en segmento lateral del lóbulo medio. Pequeñas bandas atelectásicas basales bilaterales. Superficie pleural y pericárdica sin alteraciones. Corazón de tamaño normal. Grandes vasos mediastínicos de calibre conservado. No se observan linfonodos mediastínicos de tamaño aumentado. No se observan lesiones óseas destructivas en el esqueleto torácico.
Impresión: Nódulo pulmonar sólido de 5 mm en el lóbulo medio. Indeterminado. Divertículo traqueal posterolateral derecho.